Tomografía computada de tórax

Hallazgos:
Vía aérea principal permeable. No se observa imágenes de condensación. Fina densidad lineal del vértice pulmonar derecho de aspecto residual, sin cambios. Pequeños nódulos pulmonares bilaterales, el mayor de 5 mm en el segmento basal lateral del lóbulo inferior izquierdo, sin variaciones respecto a estudio previo. No se observa derrame pleural ni neumotórax. Grandes vasos mediastínicos de trayecto y calibre normales. Corazón de tamaño normal. En la actualidad, no se observa nódulo pericárdico descrito previamente. Linfonodos hiliares y mediastínicos de tamaño normal. Linfonodos calcificados mediastínicos e hiliares derechos. Nódulos hipodensos tiroideos bilaterales de hasta 7 mm. visibles en este examen con uso de contraste. Imagen quística hepática derecha de 11 mm, sin cambios.

Impresión:
Nódulos pulmonares de naturaleza indeterminada estables en tamaño. Nódulos tiroideos.